TOMOGRAFÍA COMPUTADA DE TÓRAX

HALLAZGOS:
Carcinoma de células renales etapa IV, metástasis hepáticas, ictericia obstructiva. No se cuenta con tomografías previas. Hallazgos. Vía aérea principal permeable. No se observa focos de condensación. Pequeño nódulo paracisural izquierdo calcificado, benigno. No se observa nódulos sospechosos. Grandes vasos mediastínicos permeables y de calibre normal. Dilatación y defecto de llene compatible con trombo en la rama de la arteria pulmonar para la língula, otros defectos en ramas subsegmentarias apical del lóbulo superior derecho Y en los segmentos basales del lóbulo inferior izquierdo. Corazón de tamaño normal. No se observa derrame pericárdico. Superficie pleural lisa, sin derrame. Linfonodo paracardíaco derecho de 9 mm. Sin lesiones óseas de carácter destructivo.

IMPRESIÓN:
Adenopatía paracardíaca derecha. Tromboembolismo pulmonar segmentario y subsegmentario bilateral de aspecto agudo, sin signos de sobrecarga a derecha.